INFORME DE TC DE TÓRAX
HALLAZGOS: Tráquea y bronquios principales permeables. Estructuras vasculares mediastínicas de trayecto y calibre normal. Escasas placas calcificadas en las paredes aórticas y en el plano valvular.. Corazón de tamaño normal. Pericardio fino. Calcificaciones en arterias coronarias. Nódulo sólido de 3 mm en el segmento apicoposterior de lóbulo superior izquierdo. Opacidad nodular en el segmento lateral del lóbulo medio, aproximadamente 9 mm de diámetro. Su densidad es mixta, con componente sólido de aproximadamente 6 mm. Pequeño quiste con contenido aéreo y pared fina en el segmento basal medial del lóbulo inferior derecho de 17 mm de diámetro. No se observa derrame pleural.
IMPRESIÓN: Pequeños nódulos pulmonares de naturaleza indeterminada. Ateromatosis aórtica y coronaria.